TC de tórax
Hallazgos: Artefacto por movimiento respiratorio. Árbol traqueo-bronquial principal permeable. Leve engrosamiento difuso de las paredes bronquiales e irregularidad de la tráquea. Atelectasia casi completa del LID. Moderado derrame pleural izquierdo, con contornos convexos en la región posterior del lóbulo superior, sin realce o engrosamiento de las hojas pleurales. Pequeño nódulo sólido de 3 mm en el segmento anterior del lóbulo superior izquierdo (imagen 146). Mínimo enfisema pulmonar. Corazón de tamaño aumentado, con crecimiento de las cámaras izquierdas. Pericardio sin alteraciones. Relación VD/VI menor a 1. Defecto de llene central de las ramas segmentarias del lóbulo medio sugerentes de trombos, en este estudio no angiográfico. Diámetro del tronco de la arteria pulmonar normal. Ateromatosis aórtica. No se observa linfonodos mediastínicos aumentados de tamaño. Espondilosis dorsal multisegmentaria y calcificación del ligamento longitudinal anterior. Pequeña hernia hiatal por deslizamiento. Cálculos calcificados en el lumen vesicular.
Impresión: Signos de tromboembolismo pulmonar segmentario del lóbulo medio de aspecto agudo, sin elementos de sobrecarga ventricular derecha. Derrame pleural izquierdo moderado loculado. Atelectasia del LID. Cardiomegalia. Ateromatosis aórtica. Colelitiasis. Pequeña hernia hiatal.